TC DE TÓRAX
HALLAZGOS: Vía aérea central permeable. Múltiples opacidades en vidrio esmerilado con engrosamiento septal determinando un patrón “en empedrado”, de distribución predominantemente periférica y que compromete todos los lóbulos pulmonares, con áreas de respeto subpleural. No observo nódulos sospechosos evidentes. Superficies pleurales y pericardio sin alteraciones. Corazón de tamaño normal. Grandes vasos mediastínicos de trayecto y calibre normal. El tronco de la arteria pulmonar mide 29 mm. No se observa adenopatías mediastínicas. Tampoco hay evidencia de lesiones óseas de aspecto agresivo. Disminución difusa de la densidad hepática. Aumento de tamaño del bazo, mide 14,5 cm.
IMPRESIÓN: Hallazgos altamente sugerentes de neumonía por COVID-19. Esteatosis hepática difusa. Esplenomegalia leve.